TC de tórax
Hallazgos: Árbol traqueobronquial principal permeable. Pulmones sin imágenes de condensación ni nódulos. Opacidades en vidrio esmerilado bibasales en zonas dependiente, posiblemente hipoventilatorias. Leve enfisema pulmonar paraseptal. Engrosamiento liso del intersticio axial y periférico pulmonar bilateral. Derrame pleural laminar bilateral. Leve derrame pericárdico. Aumento de tamaño de cavidades izquierdas, especialmente VI. Calcificaciones en plano valvular aórtico, con un score de calcio de 4072 UA. Aorta ascendente dilatada, mide 4,3 cm en su porción proximal, presentando calibre normal en el resto del trayecto. Mínimas calcificaciones en aorta ascendente y segmento proximal de aorta descendente. No se observan linfonodos mediastínicos aumentados de tamaño. Espondilosis dorsal. Distancia mínima del pericardio con la tabla interna del esternón de 10 mm, medido a nivel del cuerpo distal. Lesión hipodensa exofítica renal izquierda de paredes parcialmente calcificadas.
Impresión diagnóstica: Signos de edema pulmonar. Leve derrame pleural bilateral y leve derrame pericárdico. Signos de valvulopatía aórtica. Mínimas calcificaciones aórticas. Dilatación de aorta ascendente. Leve enfisema pulmonar. Lesión hipodensa renal izquierda.